Tomografía computada de tórax

Descripción de hallazgos:
Árbol tráqueo-bronquial principal permeable. Grandes vasos mediastínicos de trayecto y calibre normal. Calcificaciones aórticas y en origen de coronaria derecha. Stent en origen de arteria subclavia izquierda. Opacidades reticulares y en vidrio esmerilado de predominio basal con áreas de panalización. Se observan además bronquiectasias y bronquioloectasias por tracción Enfisema centrolobullilar de predominio en lóbulos superiores, con alguna bulas, la mayor en segmento apical de LSD de 5.3 cm de diámetro Nódulos pulmonares bilaterales, los mayores en segmento medial de LM de 8 mm y en segmento basal lateral de LID de 7 mm, sin cambios respecto a examen previo No se observa derrame pleural. No se observa linfonodos mediastínicos aumentados de tamaño. Corazón de tamaño normal.

Impresión:
Enfermedad pulmonar difusa con elementos de fibrosis pulmonar, sin cambios respecto a examen previo. Enfisema pulmonar. Nódulos pulmonares de naturaleza indeterminada estables.